TOMOGRAFÍA COMPUTADA DE TÓRAX
HALLAZGOS: Árbol tráqueo bronquial principal permeable. No se observa focos de condensación, derrame pleural ni nódulos mayores de 3 mm. Superficies pleurales y pericardio sin alteraciones. Corazón de tamaño normal. Arteria pulmonar de calibre normal. No se observa defectos de llene intraluminales compatibles con TEP. Resto de vasos mediastínicos de calibre y trayecto conservados. No se observa linfonodos aumentados de tamaño. Esqueleto torácico sin lesiones líticas ni infiltrativas.
IMPRESIÓN: Examen negativo para tromboembolismo pulmonar. Resto sin hallazgos patológicos.